TOMOGRAFÍA COMPUTADA DE TÓRAX

HALLAZGOS:
Árbol traqueo-bronquial principal permeable. Persiste disminución del volumen pulmonar, algo menor respecto estudio previo, con mayor compromiso del lóbulo inferior derecho. Disminución en extensión y densidad del compromiso pulmonar difuso en vidrio esmerilado asociado a retículo subpleural y periférico bilateral. Existe respeto subpleural en lóbulos inferiores. Persisten las bronquiectasias por tracción en lóbulos inferiores y algunas bandas parenquimatosas, siendo mayores a derecha, Disminución significativa del engrosamiento septal. Se han resuelto los focos en vidrio esmerilado de mayor densidad del lóbulo superior derecho. No se han agregado imágenes de panalización. No se observa focos de condensación. Nódulos calcificados benignos en lóbulo medio sin cambios. No se han agregado nódulos pulmonares sospechosos. Corazón de tamaño normal. Grandes vasos mediastínicos de trayecto y calibre normales. Adenopatía retrocrural derecha de 9 mm, sin cambios con respecto a estudio previo. No se identifican otras adenopatías mediastínicas ni hiliares. No se identifican lesiones de aspecto destructivo en el esqueleto torácico. Pequeño nódulo tiroideo derecho sin cambios.

IMPRESIÓN DIAGNÓSTICA:
Enfermedad pulmonar difusa fibrosante, con patrón inconsistente con UIP, concordante con diagnóstico de referencia (secundario a Bleomicina), que en control actual presenta significativo menor compromiso por vidrio esmerilado y del retículo subpleural. Adenopatía retrocrural derecha, estable. Resto sin nuevos hallazgos relevantes que consignar.